TC DE TÓRAX

HALLAZGOS:
Árbol traqueo bronquial principal permeable. Bronquiectasias cilíndricas aisladas con algunas imágenes de impactación mucosa de bronquios subsegmentarios del lobulo superior e inferior derecho. Nódulos pulmonares sólidos bilaterales, los mayores de aproximadamente 10 mm, de igual tamaño, sin aparición de nuevos nódulos. Corazón de tamaño normal. No se identifica derrame paricárdico. Aorta y tronco supraaórticos principales permeables, de calibre conservado. Linfonodos mediastínicos paratraqueales e hiliares, sin cambios significativos de tamaño. No se observa derrame pleural ni neumotórax.

IMPRESIÓN:
Nódulos sólidos pulmonares bilaterales de naturaleza indeterminada, sin cambios respecto a estudio previo.